Antecedentes: Enfermedad severa de 2 vasos. Estudio preoperatorio cirugía coronaria.
Descripción de hallazgos: Tráquea y bronquios principales permeables. No se identifican imágenes de condensación ni nódulos pulmonares sospechosos. Bandas atelectásicas bibasales. Grandes vasos mediastínicos de calibre conservado. Escasas placas calcificadas en arco aórtico. En particular no se identifican placas cálcicas en aorta ascendente. Pericardio fino. Distancia mínima pared anterior del VD - esternón de 17 mm y a pericardio de 7 mm. Superficies pleurales sin alteraciones. Corazón de tamaño normal. Calcificaciones en vasos coronarios. Stent en DA y circunfleja. No se observan linfonodos mediastínicos aumentados de tamaño. Esqueleto torácico sin lesiones infiltrativas ni destructivas evidentes. Cambios postquirúrgicos en estómago.
Impresión: Ateromatosis aortocoronaria.